Hallazgos: Árbol traqueobronquial principal permeable. Grandes vasos mediastínicos de trayecto y calibre normal. Condensación del lóbulo inferior derecho asociada a extenso derrame pleural. Múltiples focos de condensación izquierdos con predominio en los segmentos basales. Tubo pleural derecho con extremo distal a nivel del cojinete adiposo epicárdico. Pequeño neumotórax derecho. No se observa linfonodos mediastínicos aumentados de tamaño. Corazón de tamaño normal. Ateromatosis aórtica.
Impresión diagnóstica: Focos de condensación bilaterales asociados a extenso derrame pleural derecho.